HALLAZGOS: Árbol tráqueo-bronquial principal permeable. Pulmones bien insuflados, sin imágenes de condensación ni nódulos. No se observa derrame pleural. Grandes vasos mediastínicos de trayecto normal. Tronco de la arteria pulmonar dilatado, mide 33mm. Placa de ateroma calcificada en aorta descendente. Linfonodos prevasculares y pretraqueales inferiores menores de 10mm. Corazón de tamaño normal.
IMPRESIÓN: Examen sin compromiso torácico de su enfermedad de base. Ateromatosis cálcica de la aorta torácica. Dilatación de la arteria pulmonar.